TOMOGRAFÍA COMPUTADA DE TÓRAX
DESCRIPCIÓN DE HALLAZGOS: Árbol traqueo-bronquial principal permeable, con pequeñas bronquiectasias en el lóbulo inferior derecho. Pulmones adecuadamente insuflados, sin imágenes de condensación, con algunas atelectasias subsegmentarias en lóbulo medio, língula y LLII Nódulos pulmonares sólidos bilaterales de similar tamaño que en estudio anterior. Han aparecido opacidades bilaterales, mal definidas, con densidad en vidrio esmerilado, algunas de ellas con morfología nodular; la mayor se ubica en el segmento basal lateral izquierdo y mide 12mm. Superficies pleurales y pericardio sin alteraciones. Corazón de tamaño normal. Grandes vasos mediastínicos de trayecto y calibre normales. El tronco de la arteria pulmonar mide 23mm Placas aorticas calcificadas. No se observan linfonodos mediastínicos aumentados de tamaño. Esqueleto torácico sin lesiones.
IMPRESIÓN: Nódulos pulmonares bilaterales sin cambios significativos. Aparición de opacidades bilaterales en vidrio esmerilado, de aspecto inespecífico, que pudieran ser de origen inflamatorio. Se sugiere control. Pequeñas bronquiectasias del lóbulo inferior derecho sin variaciones. Ateromatosis cálcica aórtica.